TOMOGRAFÍA COMPUTADA DE TÓRAX

HALLAZGOS:
Arbol tráqueo bronquial permeable. Nódulo pulmonar de 8.5 mm de diámetro en el segmento superior del lóbulo inferior derecho. Nódulo pulmonar de 7 mm de diámetro en el segmento lateral del lóbulo medio, adyacente a la cisura mayor. Nódulo de 2 mm en el lóbulo medio adyacente a la cisura menor. Nódulo de 3 mm de diámetro en el segmento superior del lóbulo inferior izquierdo adyacente a la cisura mayor. Opacidades lineales paralelas a la pleural a nivel del segmento superior y basal posterior del lóbulo inferior izquierdo y a nivel de segmento posterior del lóbulo superior derecho y apicoposterior del lóbulo superior izquierdo, de aspecto residual. Grandes vasos mediastínicos y sus principales ramas de calibre y trayecto conservado. Cámaras cardiacas de tamaño normal. No observo linfonodos aumentados de tamaño a nivel mediastínico ni hiliar. No observo derrame pleural ni neumotórax. Fracturas costales antiguas consolidadas.

IMPRESIÓN:
Nódulos pulmonares de naturaleza indeterminada.